TC de tórax
Antecedentes: Insuficiencia respiratoria, ventilación mecánica invasiva, sepsis foco pulmonar, deterioro en 24 horas. Se compara con examen del 1 de diciembre.
Hallazgos: Artefacto por movimiento respiratorio, especialmente en las regiones superiores, que disminuye la calidad de imagen. Tráquea permeable, con tubo en posición baja, a 16 mm de la carina. Condensación completa de los lóbulos inferiores y de gran parte de los lóbulos superiores, respetando sólo las regiones anterosuperiores de los lóbulos superiores. Esto se acompaña de nódulos y engrosamiento septal en las porciones valorables del parénquima. Hay disminución de calibre de los bronquios principales, colapso de bronquios lobares y ocupación completa por contenido hipodenso de bronquios lobares inferiores Leve derrame pleural bilateral. Grandes vasos mediastínicos de calibre conservado. Catéter central derecho con extremo distal en vena cava superior. Corazón de tamaño normal, no se observa derrame pericárdico. Sonda enteral avanzada a estómago. Fracturas costales anteriores derechas, con signos de consolidación en evolución. No se observa lesiones óseas destructivas.
Impresión diagnóstica: Extensa condensaciones bilaterales compatibles con neumonía multifocal, con signos de obstrucción bronquial por secreciones de los lóbulos inferiores. Leve derrame pleural bilateral.